TOMOGRAFÍA COMPUTADA DE TÓRAX

HALLAZGOS:
Árbol tráqueo-bronquial principal permeable. Grandes vasos mediastínicos de trayecto y calibre normal. La aorta ascendente mide 27 mm, la descendente mide 21 mm. El tronco de la arteria pulmonar mide 24 mm. Escasas calcificaciones parietales de la aorta. Pulmones bien insuflados, nódulo de 3 mm. en segmento apicoposterior del LSI. No se observa derrame pleural. No se observa linfonodos mediastínicos aumentados de tamaño. Corazón de tamaño normal. Pericardio sin alteraciones.

IMPRESIÓN:
Diminuto nódulo pulmonar, inespecífico. Calcificaciones parietales aórticas.